TC de tórax
Hallazgos: Árbol tráqueo-bronquial principal permeable. Opacidades en vidrio esmerilado periféricas en la língula asociadas a leve engrosamiento pleural, que puede corresponder a cambios post radioterapia. No se observan nódulos sospechosos ni condensaciones en el parénquima pulmonar. Resto de superficies pleurales y pericardio sin alteraciones. Corazón de tamaño normal. Grandes vasos mediastínicos de trayecto y calibre normales, permeables. No se observan linfonodos mediastínicos ni axilares aumentados de tamaño. Esqueleto torácico sin lesiones traumáticas ni infiltrativas evidentes.
Impresión: Examen sin evidencia de diseminación de primario conocido. Vidrio esmerilado y leve engrosamiento pleural en lóbulo superior izquierdo, que podría corresponder a cambios post radioterapia.